TOMOGRAFÍA COMPUTADA DE TÓRAX
HALLAZGOS: Tráquea y bronquios principales permeables. Leve dilatación bronquiolar en el segmento apical del lóbulo superior derecho. Leve a moderado enfisema pulmonar de predominio paraseptal. Focos de condensación periféricos peribroncovasculares en el segmento superior del LID. Pequeñas opacidades de relleno alveolar peribronquiolares periféricas, de predominio a derecha y en el lóbulo superior. Fino retículo subpleural bilateral, inespecífico. No se observa nódulos pulmonares de aspecto sospechoso. Nódulos sólidos subpleurales de hasta 4 mm en los segmentos basal lateral y basal anteromedial del lóbulo inferior izquierdo. No se observa derrame pleural. Linfonodos cervicales inferiores y paratraqueales menores de 10 mm. Adenopatías hiliares, las mayores a derecha de 10 mm. Pequeña adenopatía retrocrural derecha de 5 mm. Linfonodos axilares bilaterales levemente aumentados de tamaño hasta 19 mm, de morfología conservada. Corazón de tamaño normal. No se observa derrame pericárdico. Grandes vasos mediastínicos permeables. Placas de ateroma parcialmente calcificadas aórticas y en el origen de la arteria subclavia izquierda. Esqueleto torácico sin lesiones infiltrativas ni traumáticas.
IMPRESIÓN DIAGNÓSTICA: Foco de condensación del lóbulo inferior derecho y otros pequeños focos de relleno alveolar periféricos bilaterales, en considerar focos de neumonía organizada. Enfisema pulmonar. Pequeñas adenopatías mediastínicas, hiliares, cervicales inferiores y axilares bilaterales Ateromatosis aórtica.